Informe de TC de tórax

Descripción de hallazgos:
Arbol traqueo bronquial principal permeable. Nódulo de 5 mm en segmento superior del lóbulo inferior derecho, sin variaciones. Nodulo de 3 mm en el segmento lateral del lobulo medio, sin variaciones. No se observan focos de condensación. Opacidades reticulares periféricas y en vidrio esmerilado sin variaciones significativas. No se observan adenopatías mediastinicas. Grandes vasos mediastínicos de calibre conservado, permeables. Corazón de tamaño normal.

Impresión:
Nódulos pulmonares de naturaleza indeterminada, sin variaciones. Hallazgos compatibles con enfermedad pulmonar difusa, de tipo no específico, posiblemente toxicidad a drogas.